Tomografía computada de tórax

Hallazgos:
Árbol tráqueo-bronquial principal permeable, con contenido mucoso a nivel de la tráquea. Múltiples nódulos pulmonares bilaterales de distribución aleatoria, sin cambios significativos. Mínimo enfisema paraseptal en lóbulos superiores. Grandes vasos mediastínicos sin cambios. En mediastino anterior se observa leve cantidad de líquido, especialmente a derecha, que se extiende desde la región cervical anterior hasta el borde lateral de vena cava superior, de un espesor máximo de 12 mm, de discreta mayor cuantía, asociado a leve aumento de la densidad del tejido adiposo. No se observa colecciones delimitadas. Ha aparecido leve derrame pleural bilateral, de mayor cuantía a derecha, asociado a atelectasias bibasales, que han aumentado levemente de tamaño. No se observa linfonodos mediastínicos aumentados de tamaño. Corazón de tamaño normal. Esqueleto óseo sin lesiones de aspecto agresivo.

Impresión:
Leve cantidad de líquido en mediastino anterior, de discreta mayor cuantía. Leve derrame pleural bilateral, asociado a atelectasias bibasales. Resto sin variaciones significativas.